Tomografía computada de tórax
Descripción de hallazgos: Se observan densidades reticulares intralobulillares de distribución preferentemente periférica y mayor hacia las bases, con algunas imágenes aisladas de bronquiolectasias, que indican fibrosis. No se observa panal. Placas pleurales calcificadas bilaterales, algunas basales en relación a la pleura diafragmática. El árbol traqueo bronquial se observa permeable. Algunos nódulos pulmonares calcificados de aspecto benigno. No se observa linfonodos mediastínicos aumentados de tamaño. Placas de ateroma calcificadas en arco aórtico. Calcificaciones en arterias coronarias. Cámaras cardíacas de tamaño normal. No se observa derrame pericárdico. No se observa derrame pleural.
Impresión diagnóstica: Los hallazgos descritos son compatibles con asbestosis y enfermedad pleural relacionada al asbesto.